Informe de TC de tórax

Hallazgos:
Arbol tráqueo bronquial principal permeable. Pulmones bien insuflados. No identifico nódulos ni focos de condensación. No se identifican signos de neumotórax ni derrame pleural. Corazón de tamaño normal. Tronco de la arteria pulmonar mide 25 mm. Calcificaciones parietales a nivel del cayado aórtico. Vasos supraaórticos de trayecto y calibre conservado. No identifico adenopatías mediastínicas. No observo derrame pleural ni pericárdico. Esqueleto torácico sin alteraciones.

Impresión:
Examen sin hallazgos significativos.